TC DE TÓRAX
HALLAZGOS: Examen técnicamente adecuado, con buena opacificación de la arteria pulmonar y sus ramas. No se observa defectos de llene en las ramas de la arteria pulmonar compatibles con trombos. Tronco de la arteria pulmonar de 30 mm de diámetro. Corazón aumentado de tamaño, con relación VD/VI > 1. Calcificación del anillo mitral. Vena pulmonar superior derecha drena en tronco venoso braquiocefálico izquierdo. Los restantes grandes vasos mediastínicos son de trayecto normal. Ateromatosis calcificada de arterias coronarias. Cambios de cirugía de revascularización miocárdica. No se observan linfonodos mediastínicos mayores de 10 mm. Mínima cantidad de líquido en el mediastino anterior y aumento de densidad de las partes blandas de la línea media, posiblemente en contexto postquirúrgico. No se observa colecciones. Leve derrame pleural bilateral, mayor a derecha. Tráquea y bronquios principales permeables. Atelectasias subsegmentarias bibasales. No se observa nódulos pulmonares sospechosos. Leve engrosamiento septal liso bilateral, acompañado de algunas opacidades en vidrio esmerilado de predominio perihiliar. Esqueleto torácico sin lesiones infiltrativas evidentes. Alambres de esternotomía continuos, sin fractura. Electrodos epipericárdicos. Elementos de fijación en húmero izquierdo. Aumento de grosor de los planos blandos de la mama derecha, con algunos clips metálicos en el espesor del tejido mamario, asociado a opacidades lineales y reticulares subpleurales periféricas del lóbulo superior derecho y lóbulo medio, lo que puede traducir cambios post actínicos.
IMPRESIÓN: Sin evidencia de tromboembolismo pulmonar. Cardiomegalia. Algunos signos de edema pulmonar. Drenaje venoso pulmonar anómalo parcial izquierdo. Leve aumento de calibre del tronco de la arteria pulmonar. Leve derrame pleural bilateral. Ateromatosis coronaria, aórtica y de vasos supraaórticos. Cambios de aspecto post tratamiento mamarios derechos.